Descripción de hallazgos:
Árbol traqueo-bronquial principal permeable. Diminución de volumen de ambos lóbulos inferiores, con atelectasias bibasales subsegmentarias. No se identifican imágenes de condensación ni nódulos pulmonares mayores de 5 mm. Leve derrame pleural derecho, con densidad líquida. Derrame pleural laminar a izquierda. Grandes vasos mediastínicos de calibre y trayecto conservados. Corazón de tamaño normal. Adenopatía hiliar izquierda de 10 mm. No identifico otros linfonodos mediastínicos mayores 10 mm. Pequeña adenopatía cervical baja izquierda de 10 mm. Múltiples lesiones escleróticas de aspecto agresivo en cuerpos vertebrales de la columna cervical, dorsal y lumbar, con fracturas y hundimiento de las plataformas articulares de algunos cuerpos vertebrales. Fracturas antiguas de los arcos costales cuarto, quinto y sexto derechos y de la clavícula derecha. Incurvación escoliótica de convexidad derecha de la columna torácica. En segmentos visualizados del abdomen se identifica una lesión hipodensa hepática de 15 mm, no caracterizable en estudio.

Impresión:
Leve derrame pleural derecho, con opacidades de aspecto atelectásico en ambas bases pulmonares. Múltiples lesiones óseas líticas en cuerpos vertebrales de aspecto agresivo, considerar metástasis o mieloma múltiple. Adenopatías hiliar izquierda y cervical, indeterminada. Fracturas costales y clavicular derechas, de aspecto secuelar.